Tomografía computada de tórax

Hallazgos:
Árbol traqueo bronquial principal permeable. No se observan focos de condensación pulmonar. Se observa un pequeño nódulo de 3 mm en el segmento posterior del lóbulo superior derecho (imagen 138 serie 1) y otro pequeño nódulo en la cisura mayor del pulmón izquierdo de 4 mm (imagen 233, serie 1). Superficies pleurales y pericardio sin alteraciones. Corazón de tamaño normal. Grandes vasos mediastínicos de trayecto y calibre conservados. No se observan linfonodos mediastínicos aumentados de tamaño. Esqueleto torácico sin lesiones traumáticas ni infiltrativas evidentes.

Impresión diagnóstica:
Nódulos pulmonares anteriormente descritos de carácter indeterminado.